INFORME DE TC DE TÓRAX
HALLAZGOS: Árbol traqueo-bronquial principal permeable. Pulmones sin imágenes de condensación. Tres pequeños nódulos pulmonares de 3 mm, uno en segmento posterior del LII adyacente a pequeña área de opacidad en vidrio esmerilado de 6 mm (imagen 212), otro en el segmento anterior del lóbulo superior izquierdo (imagen 112) y otro en el LM (imagen 148). Nódulo subpleural de 6 mm en el segmento posterior del LII con el aspecto de un linfonodo intrapulmonar (imagen 261). No se observa signos de enfermedad pulmonar intersticial. Superficies pleurales y pericardio sin alteraciones. Corazón de tamaño normal. Grandes vasos mediastínicos de trayecto y calibre normales. No se observa linfonodos mediastínicos aumentados de tamaño. Lesiones escleróticas en plataformas articulares de algunas vertebras dorsales bajas de aspecto no agresivo.
IMPRESIÓN: Pequeños nódulos pulmonares bilaterales y pequeña opacidad en vidrio esmerilado del LII, de aspecto indeterminado. Se sugiere controlar la opacidad en vidrio esmerilado en 6-8 semanas.